Informe de TC de tórax

Hallazgos:
Tráquea y bronquios permeables. Parénquima: Sin focos de condensación o nódulos sospechosos. Pleura normal. Aorta torácica y arteria pulmonar de calibre conservado. Corazón de 100 normal. Linfonodos mediastínicos e hiliares de tamaño normal. Esófago sin lesiones. Estructura ósea sin lesiones. Pared torácica: pequeño nódulo subcutáneo posterior izquierdo de 7 mm.

Impresión diagnóstica:
Sin evidencia de diseminación torácica.